Descripción de hallazgos: Traquea y bronquios permeables y de calibre normal. Nódulo de 2 mm en el segmento anterior del lóbulo superior derecho. Linfonodo de 5 mm en el plano de la cisura menor. Linfonodo de 5 mm en el segmento superior del lóbulo inferior izquierdo, en el plano de la cisura mayor. Opacidad de aspecto hipoventilatorio posterior basal bilateral. La aorta ascendente mide 32 mm y la descendente 24 mm. La arteria pulmonar principal mide 24 mm. Corazón de tamaño normal. Linfonodos mediastínicos sin alteración. Placas calcificadas en el cayado aórtico.
Impresión: Pequeño nodulo del LSD de naturaleza indeterminada. Linfonodos cisurales. Arterioesclerosis aórtica.